TC de tórax
Hallazgos: Árbol traqueo-bronquial principal permeable, con algunas secreciones en su interior. Ascenso del hemidifragma izquierdo asociado a leve atelectasia basal. Parénquima pulmonar sin imágenes de condensación ni nódulos mayores de 3 mm. Tenues opacidades lineales periféricas en probable contexto de hipoinsuflacion. Nódulo calcificado en el segmento apical derecho, benigno. Corazón de tamaño normal. No se observa derrame pericardico Grandes vasos mediastínicos de trayecto y calibre normales. Ateromatosis calcificada de aorta y sus ramas coronarias y supraaorticas. No se observan linfonodos mediastínicos aumentados de tamaño. Hernia hiatal por deslizamiento. No se observa derrame pleural. Aplastamiento con acuñamiento anterior del cuerpo vertebral de T12.
Impresión: Hernia hiatal por deslizamiento. Ascenso del hemidiafragma izquierdo y atelectasia basal ipsilateral. Ateromatosis aortocoronaria